Informe de TC de tórax
Descripción de hallazgos: Vía aérea principal permeable. Foco de condensación que compromete el segmento posterior del lóbulo superior derecho. Opacidades en vidrio esmerilado en zonas dependientes de los lóbulos inferiores, de aspecto hipoventilatorio. No se observa derrame pleural. Grandes vasos mediastínicos de calibre normal. Corazón de tamaño normal. Leve derrame pericárdico. No se observaron adenopatías ni lesiones óseas de carácter agresivo. Disminución difusa de la densidad hepática.
Impresión: Foco de condensación del lóbulo superior derecho, hallazgo no sugerente de neumonía Covid 19. Leve derrame pericárdico. Esteatosis hepática.